Tomografía computada de tórax
Descripción de hallazgos: Árbol traqueo-bronquial principal permeable. Secreciones traqueales. Han desaparecido los focos de condensación multilobares descritos en examen previo. Nodulillos centrolobulillares, algunos en “árbol en brote” en los lóbulos inferiores, especialmente en el segmento superior del lóbulo inferior derecho. Micronódulos y nódulos en la superficie pleural de los lóbulos superiores y en su periferia, algunos asociadas a pequeñas bandas pleuroparenquimatosas. Mínimo enfisema pulmonar. Leve derrame pleural bilateral, mayor a derecha. Atelectasia basal subsegmentaria derecha en relación con derrame pleural. Pericardio sin alteraciones. Corazón de tamaño normal. Grandes vasos mediastínicos de trayecto y calibre normales. No se observa linfonodos mediastínicos aumentados de tamaño. Linfonodos hiliares bilaterales de hasta 10 mm a derecha. Esófago con contraste en su interior. Se encuentra enhebrado por sonda enteral, avanzada a abdomen. Esqueleto torácico sin lesiones infiltrativas evidentes. Secuelas de fracturas costales bilaterales. Catéter venoso central yugular derecho, con extremo distal en vena cava superior.
Impresión: Resolución de las condensaciones descritas en examen previo. Signos sugerentes de bronquiolitis infecciosa bilateral. Leve derrame pleural mayor izquierda. Patrón nodular perilinfático en lóbulos superiores, sugerente de neumoconiosis (silicosis). Pequeñas adenopatías hiliares.